TOMOGRAFÍA COMPUTADA DE TÓRAX

DESCRIPCIÓN DE HALLAZGOS:
Tráquea y bronquios principales permeables. Estructuras vasculares mediastínicas de trayecto y calibre normales. No se observa linfonodos mediastínicos aumentados de tamaño. Corazón de tamaño normal. Pericardio fino. No se observan nódulos pulmonares. Superficie pleural lisa.

IMPRESIÓN:
Sin evidencia de diseminación intratorácica de su enfermedad de base.